Tomografía computada de tórax

Descripción de hallazgos:
Árbol tráqueo-bronquial principal permeable. Grandes vasos mediastínicos de trayecto y calibre normal. Pulmones bien insuflados, con opacidades en vidrio esmerilado bilateral además de engrosamiento septal interlobulillar irregular de predominio bibasal, sin variaciones. Imágenes quísticas pequeñas, agrupadas, en el lóbulo superior derecho, las que no muestran variaciones. Persisten pequeños nódulos sin variaciones, no mayores de 2 mm. No se observa derrame pleural. Linfonodos pretraqueales y subcarinales de diámetro menos de 10 mm en su eje menor. No se observan linfonodos mediastínicos aumentados de tamaño. Corazón de tamaño normal.

Impresión:
Control de carcinoma bronquioloalveolar con nódulos pulmonares sin cambios significativos en relación a Tomografía Computada previa.